Tomografía computada de tórax
Hallazgos: Tráquea y bronquios principales permeables. No se identifican focos de condensación. Nódulo en vidrio esmerilado de 5 mm en el segmento basal posterior del lóbulo inferior derecho (imagen 291), sin cambios. Densidades lineales en el LSD y banda densa periférica en el segmento basal anterior del LID, de aspecto residual, sin cambios. Enfisema centrolobulillar sin cambios. No se identifica engrosamiento ni derrame pleural. Grandes vasos mediastínicos de calibre y trayecto conservados. Leve Ateromatosis aórtica. Corazón de tamaño normal. No se aprecia derrame pericárdico. No se observa linfonodos hiliares ni mediastínicos aumentados de tamaño. Aumento de volumen de la glándula tiroides con numerosos nódulos hipodensos. Esqueleto óseo visible sin lesiones traumáticas ni degenerativas.
Impresión diagnóstica: Lesiones de aspecto residual y pequeño nódulo subsolido en LID, sin cambios.